INFORME DE TC DE TÓRAX

HALLAZGOS:
Árbol traqueo-bronquial principal permeable. Leve engrosamiento bronquial difuso y algunas bronquiectasias y bronquiolectasias cilíndricas en el lóbulo superior derecho, bibasales y en el lóbulo medio. No se identifica imágenes de condensación. Nodulillos centrolobulillares bilaterales, también de predominio basal, algunos confluentes en el segmento basal medial del lóbulo inferior derecho. Pequeño foco de condensación subpleural en la língula. Nódulo de 4 mm en el segmento basal lateral del lóbulo inferior izquierdo (imagen 180). Superficies pleurales y pericardio sin alteraciones. Corazón de tamaño normal. Grandes vasos mediastínicos de calibre y trayecto conservado. Ateromatosis aórtica. No se identifica linfonodos mediastínicos aumentado de tamaño. Esqueleto torácico sin lesiones óseas traumáticas ni destructivas evidentes. Espondilosis dorsal multisegmentaria con nódulos múltiples de Schmörl. Nódulos hipodensos exofíticos en el riñón derecho, de aspecto quístico.

IMPRESIÓN:
Bronquiectasias bilaterales y algunos signos inflamatorios de la vía aérea pequeña, que pueden estar en contexto de enfermedad de base. Pequeños focos de relleno alveolar en língula y lóbulo inferior derecho, de aspecto inflamatorio. Ateromatosis aórtica.